Informe de TC de tórax

Descripción de hallazgos:
Árbol tráqueo-bronquial principal permeable. Grandes vasos mediastínicos de trayecto y calibre normal. Se observa un nódulo ovalado de 2 cm de diámetro en el segmento apical del lobulo superior derecho. Nódulo de 9 mm en el lóbulo medio, periférico. Derrame pleural bilateral, asociado a condensación con broncograma aéreo en los lobulos inferiores. . Tubo de drenaje mediastinico subxifoideo con su extremo distal insinuado hacia el plano de la cisura pleural mayor a derecha. Neumotórax derecho leve. Masa mediastínica paratraqueal derecha, redondeada, de 5 cms aproximadamente, que impresiona corresponder a adenopatías confluentes. Adenopatías paratraqueales, paraaorticas e hiliar derechas.. Corazón de tamaño normal, con engrosamiento pericárdico y derrame residual. Placas de ateroma calcificadas en aorta y las arterias coronarias. Lesión focal de 2.6 x 1.8 cm en la cola del páncreas, quística, que impresiona comunicado con el conducto de wirsung. Atrofia renal izquierda.

Impresión diagnóstica:
Nódulo pulmonar derecho asociado a masa mediastinica paratraqueal derecha, que más probablemente corresponden a adenopatías, hallazgos compatibles con enfermedad neoplásica. Pequeño nódulo pulmonar en el lóbulo medio. Leve derrame pleural bilateral y condensación asociada. Leve neumotórax derecho. Derrame pericárdico residual. El tubo drenaje presenta su extremo en el hemitórax derecho. Ateromatosis calcica de la aorta y de arterias coronarias. Lesión focal quística del páncreas que se sugiere estudia con resonancia magnética ¿Tumor mucinoso papilar?.